Tomografía computada de tórax

Antecedentes:
Nódulos pulmonares. Obs enfermedad pulmonar difusa. Opacidad en vidrio esmerilado en regresión. Se compara con estudios anteriores.

Descripción de hallazgos:
Árbol traqueobronquial principal permeable. Los pequeños nódulos pulmonares visualizados previamente no presentan cambios de morfología ni tamaño. No han aparecido otros nódulos. Persiste un aumento de densidad focal con atenuación en vidrio esmerilado basal posterior derecha sin cambios significativos y que no presenta componente sólido. Estas opacidades son muy tenues en el lado izquierdo. No se observa desarrollo de fibrosis pulmonar o aparición de retículo en otras áreas del parénquima. Pleura y pericardio sin alteraciones. Grandes vasos mediastínicos de calibre normal. Corazón de tamaño normal. Calcificaciones en vasos coronarios. No observo linfonodos aumentado de tamaño. No se observan lesiones óseas de aspecto agresivo. Cambios degenerativos en columna dorsal.

Impresión diagnóstica:
Nódulos pulmonares sólidos sin cambios con respecto a estudios previos. Opacidad en vidrio esmerilado basal posterior derecha inespecífica sin cambios significativos.